HALLAZGOS: Examen técnicamente suficiente, con buena opacificación de la arteria pulmonar y sus ramas principales. No se observa defectos de llenado sugerentes de trombos. Tronco de la arteria pulmonar mide 29 mm. Aorta torácica de calibre normal. Pequeña placa calcificada parietal aórtica. Lipoma paracavo como variante. Cámaras cardíacas de tamaño normal, con relación ventricular conservada. Superficies pleurales y pericardio sin alteraciones. Adenopatía paratraqueal superior derecha de 11 mm e hiliares bilaterales de hasta 12 mm. Vía aérea principal permeable. Focos de condensación y opacidades en vidrio esmerilado parcheadas, de distribución periférica y en menor medida peribroncovascular, que comprometen todos los segmentos pulmonares, sin predominio cráneo-caudal. Comprometen aproximadamente 30-40% del parénquima pulmonar. No se observa lesiones óseas de aspecto agresivo. Pequeños focos escleróticos aislados costales izquierdo, con aspecto de focos de enostosis. Nódulo redondeado suprarrenal izquierdo de 15 mm con densidad grasa.
IMPRESIÓN: Sin evidencia de tromboembolismo pulmonar. Neumonía multifocal con patrón indeterminado para COVID-19. Adenopatías hiliares y mediastínica, de aspecto reactivo. Ateromatosis aórtica. Mielolipoma suprrarenal izquierdo.